TC de tórax

Hallazgos:
Árbol traqueo-bronquial principal permeable. Vidrio esmerilado difuso parcheado, principalmente peribroncovascular , con leve predominio en los lóbulos superiores, asociado a engrosamiento del intersticio interlobulillar y aisladas bronquiolectasias por tracción, sin identificar áreas de panal. Imagen quística bilobulada de 8 mm en segmento medial del lóbulo medio, inespecífica. Pequeños nódulos calcificados bilaterales, benignos. No se observa nódulos de morfología sospechosa. No se identifica derrame pleural ni pericárdico. No se identifica adenopatías mediastínicas ni hiliares. Grandes vasos mediastínicos de trayecto calibre normal. Calcificaciones parietales en el arco aórtico. Esqueleto torácico sin lesiones óseas traumáticas ni destructivas Hernia hiatal por deslizamiento.

Impresión diagnóstica:
Enfermedad pulmonar intersticial difusa con algunos elementos de fibrosis, con patrón indeterminado, considerar dentro del diagnóstico diferencial neumonitis por hipersensibilidad y NSIP. Hernia hiatal.